HALLAZGOS: Vía aérea principal permeable. No se observa focos de condensación. Leve enfisema pulmonar centrolobulillar. Bandas atelectásicas en los segmentos anteriores de los lóbulos superiores, lóbulo medio y lóbulo inferior izquierdo. No se identifica nódulos pulmonares mayores de 5 mm. No se observa derrame pleural. Superficie pleural lisa. Grandes vasos mediastínicos permeables y de calibre conservado, con placas de ateroma parcialmente calcificadas aórticas. Pequeño nódulo hipodenso tiroideo izquierdo de 4 mm. Corazón de tamaño normal, no se observa derrame pericárdico. Extensas calcificaciones en arterias coronarias. No se observa linfonodos mediastínicos aumentados de tamaño. Pequeña hernia hiatal por deslizamiento. Esqueleto torácico sin lesiones destructivas.
IMPRESIÓN: Sin evidencias de diseminación secundaria. Enfisema pulmonar. Ateromatosis aortocoronaria. Pequeño nódulo tiroideo izquierdo.